Informe de TC de tórax
Hallazgos: Árbol traqueo-bronquial principal permeable. Persiste dilatación bronquial en el lóbulo inferior derecho en relación a banda cicatricial. Bronquielectasias periféricas en recesos costofrénicos. Se ha hecho evidente retículo asociado a vidrio esmerilado subpleural en el aspecto posterior de ambos lóbulos inferiores y, en menor medida, los superiores, así como hacia anterior del LM (segmentos medios). En LSD las opacidades en vidrio esmerilado comprometen áreas peribroncovasculares. No han aparecido focos de condensación ni nuevos nódulos pulmonares. Se mantienen los nódulos calcificados bilaterales de hasta 4 mm, benignos, sin cambios. Nódulo subsólido subpleural en el lóbulo inferior izquierdo, actualmente presenta mayor densidad y mantiene su tamaño de 5 mm (imagen 205). Persiste leve enfisema centrolobulillar y paraseptal substancial. Superficies pleurales sin alteraciones. Corazón de tamaño conservado. No se observa derrame pericárdico. Grandes vasos mediastínicos de trayecto y calibre normal. Ateromatosis aórtica, coronaria y en troncos supra-aórticos. No han aparecido linfonodos mediastínicos, hiliares ni axilares aumentados de tamaño. Esqueleto torácico sin lesiones de aspecto agresivo. Secuelas de fracturas costales bilaterales consolidadas. Hernia de Bochdalek bilateral, con contenido adiposo, sin cambios. Nódulo tiroideo izquierdo, de 8 mm de diámetro transverso, sin variaciones significativas. Resto del estudio no ofrece nuevos hallazgos relevantes que consignar.
Impresión: Sin evidencia de diseminación torácica. Signos de enfermedad pulmonar intersticial difusa con patrón indeterminado para UIP. Resto sin cambios significativos que consignar.